Informe de TC de tórax
Descripción de hallazgos: Árbol traqueo-bronquial principal permeable. Pulmones sin imágenes de condensación ni nódulos mayores de 4 mm. Catéter de quimioterapia con su extremo distal en vena cava superior. Superficies pleurales y pericardio sin alteraciones. Corazón de tamaño normal. Grandes vasos mediastínicos de trayecto y calibre normales. No se observa linfonodos mediastínicos de tamaño mayor a 10 mm. Esqueleto torácico sin lesiones.
Impresión: Examen sin hallazgos de diseminación secundaria.